Hallazgos: Árbol tráqueo-bronquial principal permeable. Focos de condensación bibasales y opacidades en vidrio esmerilado parcheados, bilaterales y predominio periférico. Superficies pleurales y pericardio sin alteraciones. No se observa derrame pleural. Corazón de tamaño normal. No se observa derrame pericárdico. Grandes vasos mediastínicos de trayecto y calibre normal. No se observan linfonodos mediastínicos aumentado de tamaño.. Hígado de morfología normal, con disminución difusa de su densidad.
Impresión diagnóstica: Hallazgos altamente sugerentes de neumonía COVID-19. Esteatosis hepática difusa.